Hallazgos:
Árbol traqueo-bronquial principal permeable. Pequeño traqueocele posterior derecho. No se identifica focos de condensación ni nódulos pulmonares sospechosos. Atelectasia subsegmentaria basal izquierda. Superficies pleurales y pericardio sin alteraciones. Corazón de tamaño normal. Grandes vasos mediastínicos de calibre y trayecto habitual. Desarrollo de tejido tímico en mediastino anterior. No se identifican linfonodos mediastínicos mayores de 10 mm. Esqueleto torácico sin lesiones infiltrativas. Imagen corticada adyacente al aspecto inferior de la apófisis espinosa de T6, probablemente fractura avulsiva antigua.

Impresión:
Examen sin evidencias de diseminación torácica de primario conocido.